TOMOGRAFÍA COMPUTADA DE TÓRAX

HALLAZGOS:
Se identifica patrón reticular intra-lobulillar bilateral, de distribución periférica con discreto gradiente ápico basal, asociado a bronquiectasias por tracción, sin identificar elementos de panal, al menos como elemento predominante. No identifico nódulos significativos. No se visualizan focos de condensación. Algunos elementos aislados de enfisema septal y centro lobulillar. Bandas apicales de aspecto residual. Corazón de tamaño conservado. No identifico alteraciones a nivel pleural ni pericárdico. Calcificaciones parietales a nivel aórtico y de arterias coronarias. Adenopatías para-traqueales derechas que miden hasta 10 mm No se identifican alteraciones a nivel del esqueleto torácica.

IMPRESIÓN:
Enfermedad pulmonar difusa con elementos de fibrosis con patrón de posible UIP. Ateromatosis aórtica y de las arterias coronarias.